Hallazgos: Vía aérea principal permeable. Ha disminuido el derrame pleural izquierdo, siendo leve. Nuevos focos de condensación y vidrio esmerilado en los segmentos apical y anterior del lóbulo superior derecho y en el segmento apicoposterior del lóbulo superior izquierdo. Las restantes áreas de compromiso pulmonar bilateral no han variado significativamente en extensión, salvo discreta disminución de densidad de algunas condensaciones. Corazón y vasos del mediastino sin cambios. No se observa adenopatías. Resto del examen sin nuevos hallazgos significativos que consignar.